Hallazgos: Tráquea y bronquios principales permeables. Nódulo subpleural de 4 mm. en el segmento superior del lóbulo inferior derecho. Opacidad nodular, mal delimitada en segmento medial del lóbulo medio, para-mediastínica. No observo derrame pleural ni neumotórax. Las imágenes disponibles de la región cervical inferior muestran una imagen sugerente de un ganglio necrótico, de ubicación yugular baja izquierda, que mide por lo menos 17 mm. Aorta y arteria pulmonar de calibre normales. En el hilio pulmonar izquierdo se ve una adenopatía de límites imprecisos, centro necrótico, de 16 mm.
Impresión: Pequeños nódulos y opacidad nodular pulmonar para-mediastínica, de carácter indeterminado. Adenopatía cervical baja izquierda, de aspecto sospechoso, se sugiere estudiar dirigidamente. Adenopatía en el hilio pulmonar izquierdo.